TC de tórax
Hallazgos: Árbol tráqueo-bronquial principal permeable. Grandes vasos mediastínicos de trayecto y calibre normal. Pulmones moderadamente insuflados, sin imágenes de condensación. Pequeñas bandas atelectásicas en ambos pulmones. Nodulo solido de 6 mm en segmento medial del LM. Leve derrame pleural derecho. En el mediastino posterior se observa nódulo hipodenso de 15 mm, adyacente a la vena ácigos. Corazón de tamaño normal. Ginecomastia bilateral.
Impresión diagnóstica: Pequeñas bandas atelectásicas en ambos pulmones. Nódulo hipodenso en mediastino posterior, de naturaleza indeterminada, para caracterizarlo seria de utilidad TC o RM contrastadas. Nódulo pulmonar indeterminado del LM.